TOMOGRAFÍA COMPUTADA DE TÓRAX

HALLAZGOS:
Árbol tráqueo-bronquial principal permeable. Grandes vasos mediastínicos de trayecto y calibre normal. Escasas placas ateromatosas calcificadas en las paredes del arco aortico y en la arteria subclavia izquierda. Nodulo de 2,6 mm en el segmento anterior del LSD. Nódulo de 3,4 mm en el segmento superior del LII, paracisural. Banda atelectasica en el lobulo medio. No se observa derrame pleural. No se observa linfonodos mediastínicos aumentados de tamaño. Corazón de tamaño normal. Calcificaciones en la arteria coronaria descendente anterior. Nodulo hipodenso de 8 mm en el lobulo tiroídeo izquierdo.

IMPRESIÓN DIAGNÓSTICA:
Pequeños nodulos pulmonares de naturaleza indeterminada. Ateromatosis calcica aortica y coronaria.